TC de tórax

Descripción de hallazgos:
Corazón y estructuras vasculares de mediastino de calibre y trayecto normales. No observo derrame pericárdico. Derrame pleural bilateral, de leve cuantía a derecha, y moderado a izquierda, no se reconoce nódulos o masas pleurales. Tráquea y bronquios principales permeables. No observo nódulos pulmonares mayores de 4 mm. Con respecto del esqueleto torácico no se reconoce lesiones destructivas.

Impresión:
Moderado derrame pleural.